TC de tórax
Hallazgos: Vía aérea principal permeable. Ha desaparecido el nódulo previamente visible en el LSD en el estudio anterior. En el LSI se observa un nódulo de 4 mm (imagen 67) sin cambios. Se ha hecho visible una opacidad nodular de 6 mm en segmento basal lateral izquierdo (img.109) donde previamente había atelectasia. No se observan otros nódulos de más de 3 mm. No se observan imágenes de condensación. Pequeñas atelectasias lineales bibasales. Superficies pleurales y pericárdicas sin alteraciones. No se observa derrame pleural. Corazón de tamaño normal. Grandes vasos mediastínicos de trayecto y calibre normales. El tronco de la arteria pulmonar mide 27 mm y la aorta descendente mide 32 mm. No se observan linfonodos mediastínicos mayores de 10 mm. Fractura de 11mo arco costal izquierdo posterior consolidada. Cambios degenerativos de segmentos torácicos de columna.
Impresión: Regresión del nódulo del LSD, con mayor probabilidad inflamatorio. Pequeños nódulos pulmonares izquierdos de naturaleza indeterminada.